Tomografía computada de tórax
Descripción de hallazgos: Árbol tráqueo-bronquial principal permeable. Grandes vasos mediastínicos de trayecto y calibre normal. Pulmones bien insuflados, sin imágenes de condensación. En relación a estudio previo han disminuido de tamaño los nódulos pulmonares, a modo de ejemplo aquel nódulo de segmento apical de LSD (imagen 63) media 10 mm. y ahora 3 mm. Nódulos de segmento apical de LSD (imagen 71) media 6 mm. y ahora 2 mm. El resto de los nódulos han disminuido de tamaño y no han aparecido nuevos. No se observa derrame pleural. No se observa linfonodos mediastínicos aumentados de tamaño. Corazón de tamaño normal. Vía venosa derecha con extremo distal en vena cava superior.
Impresión diagnóstica: Control de neoplasia diseminada en quimioterapia con signos de respuesta parcial. Nódulos pulmonares de menor tamaño.